TC de tórax
Descripción de hallazgos: Tráquea y bronquios principales permeables, de calibre normal. Pulmones adecuadamente insuflados. Aumento del número de los múltiples nódulos sólidos y en vidrio esmerilado de distribución azarosa, de predominio en lóbulos superiores y en segmentos superiores de los lóbulos inferiores. Muchos de estos nódulos se encuentran cavitados. Nódulos sólidos de mayor tamaño y bordes espiculados bilaterales, como en el segmento apicoposterior del lóbulo superior izquierdo de 8 mm (60) y en el segmento basal posterior del lóbulo inferior derecho de 13 mm (240), entre otros. Múltiples quistes pulmonares bilaterales de morfología irregular, paredes gruesas y de predominio en segmentos superiores, miden hasta 20 mm. Atelectasias subsegmentarias bilaterales. Persiste el neumotórax bilateral de mayor cuantía, actualmente moderado, se asocia a áreas de engrosamiento y retracción de la pleura, adherencias y zonas de loculación, lo que sugiere cronicidad. No observo condensación ni derrame pleural. No se observa linfonodos mediastínicos mayores de 10 mm. Corazón de tamaño normal. Sin derrame pericárdico. Grandes vasos mediastínicos de trayecto y calibre normal. Múltiples lesiones escleróticas en esternón, cuerpos vertebrales (T3-9-11 y L2), cabeza humeral izquierda y costales. Lesión lítica que determina expansión y adelgazamiento cortical del 7mo arco costal derecho.
Impresión diagnóstica: Múltiples nódulos pulmonares, muchos de ellos cavitados, sugieren lesiones metastásicas de sarcoma, menos probablemente histiocitosis de células de Langerhans. Moderado neumotórax bilateral, crónico. Lesión lítica que determina expansión y adelgazamiento cortical del 7mo arco costal derecho y lesiones escleróticas en esqueleto torácico.